Informe de TC de tórax
Hallazgos: Dos tubos de drenaje subdiafragmáticos con extremo distal en el mediastino posterior en relación a una colección que se observaba previamente. Se observa líquido, aumento difuso densidad tejido adiposo periesofágico inferior y algunas burbujas aéreas. No se identifican colecciones definidas en este control. Sonda enteral avanzada al abdomen. Se han instalado dos tubos de drenaje pleural. Uno en el tercio medio del hemitórax derecho, en relación al espacio pleural de la pared posterior. Un segundo tubo de drenaje se ubica en el hemitórax superior izquierdo en situación paramediastínica. Ha disminuido el derrame pleural bilateral. A derecha se observan algunas burbujas en el espesor del derrame. Neumotórax laminar derecho, de leve mayor cuantía. En control actual se observa también la presencia de leve neumotórax izquierdo. Tubo traqueal a 30 mm de la carina. Árbol traqueo-bronquial principal permeable, con algunas secreciones en tráquea distal. Bronquiectasias quísticas y cilíndricas en el segmento anterior del lóbulo superior izquierdo y língula sin cambios. Atelectasia parcial del lóbulo inferior derecho, con reexpansión del segmento superior. Persisten las atelectasias segmentarias del LM y LII. No han aparecido focos de condensación. No se aprecia derrame pericárdico. Persisten linfonodos mediastínicos levemente aumentados de tamaño. Leve neumomediastino superior. Moderado enfisema de partes blandas de la pared torácica, en región cervical y axilar bilaterales, de leve mayor cuantía a derecha. Catéter venoso yugular derecho con extremo distal en vena cava superior, sin cambios de posición. Sonda enteral con extremo distal infradiafragmático. Resto del examen no muestra cambios significativos.
Impresión diagnóstica: Cambios inflamatorios periesofágicos inferiores sin colecciones ni evidente filtración en el mediastino. Derrame pleural bilateral leve de menor cuantía que en estudio previo. Atelectasia pasiva en las regiones basales. Leve neumotórax bilateral. Enfisema la pared torácica.